Informe de TC de tórax

Descripción de hallazgos:
Pulmones bien insuflados. En relación a bronquio de la língula se observa masa sólida de bordes espiculados de aproximadamente 2,3 x 3,5 cm en directa relación con este bronquio y adyacente a pleura mediastínica la cual parece infiltrarla. Además, se observa un nódulo sólido de aproximadamente 10 mm en segmento posterior del lóbulo inferior derecho. Otro nódulo en vidrio esmerilado en segmento posterior del lóbulo inferior derecho. En el resto del parénquima pulmonar se observan algunos nódulos centroacinares, en configuración de árbol en brote de predominio en lóbulos superiores. La pleura adyacente a segmento ápico-posterior del lóbulo superior izquierdo se observa un área de 7 cm de engrosamiento hasta 2 cm., con borde mal definido al parénquima pulmonar adyacente y destruye y provoca lisis del arco posterior de la tercera costilla. Corazón de tamaño conservado. Cirugía de revascularizacion miocardica. Pericardio sin alteraciones. Se observan adenopatía paraaórtica y subcarinal, esta última de 1,3 cm. Nódulo tiroideo derecho de aproximadamente 2,5 cm. Se observa lesión lítica en cuerpo vertebral (elementos posteriores) de 4° costilla y segmento anterior de 11° cuerpo vertebral.

Impresión diagnóstica:
Masa pulmonar sugerente de neoplasia broncogénica, asociada a lesión pleural, adenopatías mediastínicas y lesiones óseas y líticas. Nódulo solido en lóbulo inferior izquierdo y subsólido en LID.